Informe de TC de tórax
Hallazgos: Árbol traqueo-bronquial principal permeable. No se observa imágenes de condensación. Nódulo calcificado de 2 mm en el segmento basal lateral del lóbulo inferior derecho, benigno (imagen 192). Nódulo solido de 7 mm en el segmento basal anteromedial del lóbulo inferior izquierdo (imagen 205) Banda atelectásica en el lóbulo medio Superficies pleurales y pericardio sin alteraciones. Corazón de tamaño normal. Grandes vasos mediastínicos de trayecto y calibre normales. No se observa linfonodos mediastínicos mayores de 10 mm. Linfonodos hiliares de hasta 10 mm a derecha. Masas de densidad de partes blandas paravertebrales bilaterales en los siguientes niveles: desde T2 a T4 principalmente izquierda, nivel T5 izquierdo, de T7 a T9 principalmente a derecha, que no producen destrucción ósea pero que se extienden al canal vertebral por de neuroforámenes, especialmente la de ubicación más alta. Nódulos tiroideos bilaterales. Lesión ósea lítica del manubrio esternal de aspecto no agresivo. Secuelas de fractura del segundo arco costal anterior izquierdo. Pequeñas imágenes hipodensas en cuerpos vertebrales dorsales inferiores y lumbares. Esclerosis del aspecto antero inferior del cuerpo vertebral L2.
Impresión diagnóstica: Masas paravertebrales bilaterales de aspecto neoplásico, con extensión al canal raquídeo. Se sugiere complementar estudio con RM. Nódulo pulmonar del LII, de naturaleza indeterminada. Nódulos tiroideos.